Tomografía computada de tórax
Hallazgos: Tubo orortraqueal, con su extremo distal a 4 cm de la carina. Vía venosa central yugular derecha, con su extremo distal en la vena cava superior. Árbol traqueo-bronquial principal permeable. Pulmones hipoinsuflados. Parénquima pulmonar parcialmente evaluable por artefacto de movimiento, en estas condiciones no se aprecian nódulos mayores a 3 mm. Atelectasias de ambos lóbulos inferiores. Leve derrame pleural bilateral. Pericardio sin alteraciones. Corazón aumentado de tamaño. Grandes vasos mediastínicos de trayecto y calibre normales. No se observan linfonodos mediastínicos aumentados de tamaño. Esqueleto torácico sin lesiones.
Impresión: Atelectasias de ambos lóbulos inferiores. Leve derrame pleural bilateral. Cardiomegalia.